Tomografía computada de tórax
Hallazgos: Árbol tráqueo-bronquial principal permeable. Persiste engrosamiento de las paredes bronquiales. Atelectasias subsegmentarias en lóbulo medio y basales derechas. No se observa focos de condensación. Persiste nódulo en vidrio esmerilado en el segmento apical del lóbulo superior derecho (imagen 45) de 7 mm, sin cambios de tamaño respecto a examen previo. No han aparecido otros nódulos mayores a 4 mm. Superficie pleural sin alteraciones. No se observa derrame pleural Pericardio fino. Corazón de tamaño normal. Stent coronario. Ateromatosis coronaria. Grandes vasos mediastínicos de trayecto y calibre conservados. No se observa linfonodos mediastínicos aumentados de tamaño, algunos de ellos parcialmente calcificados. Esqueleto torácico sin lesiones traumáticas ni destructivas. Costilla bífida izquierda. Hemangiomas de cuerpos vertebrales dorsales.
Impresión diagnóstica: Nódulo pulmonar subsólido derecho persistente, estable en tamaño. Ateromatosis coronaria.